Tomografía computada de tórax
Hallazgos: Examen técnicamente adecuado, aunque con poca representación del contraste en las bases pulmonares. No se observan defectos de llene en el árbol arterial pulmonar compatibles con trombos. Tronco de la arteria pulmonar de 33 mm de diámetro. Cardiomegalia. Cámaras cardiacas con relación VD/VI < 1. Arco bovino. Ateromatosis cálcica coronaria, del cayado aórtico y de la aorta descendente, la cual es elongada y en las porciones visibles del abdomen presenta aneurisma con prótesis endovascular. Reflujo de contraste a través de las venas suprahepáticas, lo que es sugerente con reflujo tricuspídeo. Linfonodo pretraqueal de 13 mm en su eje corto. Superficies pleurales y pericardio sin alteraciones. Árbol traqueo-bronquial principal permeable. Pulmones adecuadamente insuflados, sin imágenes de condensación ni nódulos. Enfisema paraseptal y centrolobulillar. Bronquielectasias basales izquierdas. Espondilosis dorsal multisegmentaria.
Impresión: Examen sin evidencias para TEP. Dilatación de la arteria pulmonar. Ateromatosis coronaria y aórtica. Cardiomegalia, con signos de reflujo tricuspídeo. Enfisema paraseptal y centrolobulillar. Adenopatía pretraqueal, inespecífica.